ANTECEDENTES CLÍNICOS:
covid 19

HALLAZGOS:
Vía aérea central principal permeable. Pequeño foco de condensación en el segmento posterior de lóbulo superior izquierdo asociado a leve dilatación bronquial y bronquioloectasias. También se aprecian algunas opacidades en vidrio esmerilado y focos de relleno alveolar hacia el aspecto posterior de los segmentos basales de lóbulos inferiores, mayores a derecha. Superficies pleurales y pericardio sin alteraciones. Corazón de tamaño normal. Calcificaciones en vasos coronarios. Leve dilatación del arco aórtico distal y de la aorta descendente proximal que alcanzan aproximadamente los 40 mm. Restantes grandes vasos mediastínicos de calibre y trayecto conservado. Calcificaciones parietales en región sinusal y en el arco aórtico. Tronco de la arteria pulmonar de 26 mm. No identifico linfonodos mediastínicos mayores de 10 mm. Esqueleto torácico sin lesiones agresivas evidentes. Signos de daño hepático crónico.

IMPRESIÓN:
Imágenes inespecíficas para neumonía covid 19, por lo que este y otros diagnósticos diferenciales de naturaleza inflamatoria -infecciosa deben ser considerados. Leve dilatación del arco y aorta descendente proximal. Ateromatosis aortocoronaria.